HALLAZGOS:
Árbol traqueo-bronquial principal permeable. No se identifican imágenes de condensación ni nódulos sospechosos mayores de 5 mm. Pequeñas opacidades nodulares bilaterales entre 1 y 4 mm, inespecíficas, con la de mayor tamaño en el segmento apical del lóbulo superior derecho (imagen 59). Discretas opacidades lineales subpleurales en el aspecto posterior de ambos lóbulos inferiores, que desaparecen casi completamente con el prono, posiblemente atelectásicas. Bandas atelectásicas en ambos lóbulos inferiores. Grandes vasos mediastínicos de calibre y trayecto normales. Tronco de la arteria pulmonar de 26 mm. No se observa derrame pericárdico significativo ni pleural. Corazón de tamaño normal. No se identifican adenopatías mediastínicas ni axilares. Esqueleto torácico sin lesiones agresivas evidentes. Algunos cambios degenerativos en columna dorsal.

IMPRESIÓN DIAGNÓSTICA:
Pequeños nódulos pulmonares, inespecíficos.